INFORME DE TC DE TÓRAX

HALLAZGOS:
Neumotórax severo del lado izquierdo, que determina colapso de la mayor parte del campo pulmonar izquierdo y desplazamiento de las estructuras mediastínicas hacia la derecha, con inversión del hemidiafragma izquierdo. Tubo traqueal bien posicionado. Arbol traqueo bronquial principal permeable. Se obtuvo una buena representación del territorio arterial pulmonar mediante la inyección de medio de contraste, determinando un tronco de la arteria pulmonar de calibre normal. Hay material hipodenso ocupando las ramas segmentarias apical y anterior del lóbulo superior derecho, las correspondientes al lóbulo medio, segmento superior del lóbulo inferior derecho, a izquierda se observa similares hallazgos en rama segmentaria inferior de la língula, basal anterior, posterior y lateral. La relación de diámetro entre el ventrículo derecho y el ventrículo izquierdo es menor a 1. La aorta torácica presenta calibre normal. En el parénquima pulmonar destaca la presencia de defectos hipodensos en cuña en ambos lóbulos inferiores, mayor a izquierda, compatibles con infartos pulmonares, además se observa un extenso foco de condensación que compromete el lóbulo inferior derecho y la región central del lóbulo medio que más probablemente corresponda a un foco neumónico. Derrame pleural izquierdo hipodenso, leve a moderado. Persisten fracturas costales a izqueirda, sin variación. Vía venosa central izquierda, con extremo distal a nivel de la vena cava superior.

IMPRESIÓN DIAGNÓSTICA:
Tromboembolismo pulmonar bilateral. Neumotórax izquierdo a tensión. Extenso foco neumónico del lóbulo inferior derecho y lóbulo medio. Infartos pulmonares que predominan en el lóbulo inferior izquierdo.